TC DE TÓRAX

Antecedentes clínicos densidad de Ca de mama y Ca de colon tratados. Síndrome febril. sospecha de celulitis de pared costal vs NAC. Se dispone de tomografía computada de 2016 para comparar. Hallazgos. Tráquea y bronquios permeables. Pérdida de volumen del LSI asociado gruesa bandas fibrorretractiles pleuroparenquimatosas. Atelectasia parcial cicatricial del LM. No se identifican áreas de condensación. Se han agregado varios nódulos pulmonares bilaterales sólidos de distribución aleatoria bilaterales de hasta 5 mm. Persisten nódulos pulmonares de 4 mm en lóbulo superior derecho y lóbulos inferiores, sin variación. Patrón de atenuación en mosaico pulmonar bilateral, con vidrio esmerilado parchado, inespecífico. Engrosamiento septal en lóbulo superior izquierdo no visible en estudio previo. Leve derrame pleural izquierdo, de leve mayor cuantía. Corazón de tamaño normal. Leve derrame pericárdico. Calcificaciones en arterias coronarias. Arteria pulmonar de calibre normal. Ateromatosis aórtica y de troncos vasculares supraaórticos, sin cambios. Tejido paratraqueal superior derecho de 5 mm de espesor no visible en estudio previo. Linfonodos mediastínicos e hilares, sin cambios. Linfonodo cervical bajo de 9 mm, sin variación. No se han agregado adenopatías axilares. Engrosamiento pleural anterior izquierdo retráctil de 13 mm de espesor, de leve mayor tamaño (previo . 11 mm). Persiste alteración estructural ósea de arcos costales anteriores izquierdos, con fracturas antiguas y calcificaciones exhuberantes,probablemente secuelas de tratamiento, que no ha variado respecto del control previo. Se ha agregado fractura con acuñamiento anterior del cuerpo vertebral T5. Cambios postquirúrgicos de mastectomía izquierda. Leve aumento de densidad y calcificaciones de tejido celular subcutáneo de la pared torácica anterior izquierda, que no ha variado respecto del control previo.

IMPRESIÓN:
Nódulos pulmonares bilaterales no visibles en estudio previo, probablemente secundarios. Derrame pleural izquierdo leve, de leve mayor cuantía. Tejido de paretes blandas paratraqueal superior derecho, de carácter inespecífico ¿fibrosis? Escaso derrame pericárdico. Engrosamiento septal del LSI, pudiera corresponder a edema o a linfangitis. Acuñamiento vertebral dorsal. Resto sin cambios.